Informe de TC de tórax
Hallazgos: Examen técnicamente adecuado, con buena opacificación de la arteria pulmonar y sus ramas. No se observa defectos de llene en el árbol arterial pulmonar compatibles con trombos. En las ramas para los segmentos basales del lóbulo inferior derecho se observa finas imágenes lineales hipodensas que podrían corresponder a trombos residuales, ya descritas en tomografía previa de diciembre de 2016. Leve disminución de calibre focal de la rama lobar inferior izquierda, de aspecto residual. Tronco de la arteria pulmonar de 24 mm de diámetro. Cámaras cardiacas de tamaño conservado, con relación VD/VI < 1. Restantes vasos mediastínicos sin alteraciones. Como variante anatómica se observa origen de la arteria vertebral izquierda desde el arco aórtico. No se observa linfonodos mediastínicos aumentados de tamaño. Superficies pleurales y pericardio sin alteraciones. Árbol traqueo-bronquial principal permeable. Pulmones adecuadamente insuflados, sin imágenes de condensación ni nódulos sospechosos. Esqueleto torácico sin lesiones.
Impresión diagnóstica: Examen sin evidencias de tromboembolismo pulmonar.